TC de tórax
Hallazgos: Condensación de prácticamente la totalidad del lóbulo medio y parcial del lóbulo inferior derecho, con broncograma aéreo. No se observan signos de necrosis o abscedación. No identifico neumotórax ni derrame pleural. Se observan fenómenos hipo-ventilatorios en el aspecto posterior de ambos pulmones. Árbol traqueo bronquial principal permeable. Corazón de tamaño normal. Aorta de trayecto y calibre habitual. No identifico adenopatías mediastínicas.
Impresión: Neumonia bilobar del lóbulo inferior derecho y medio con mayor compromiso del lóbulo medio, sin signos de complicación en la actualidad.